Informe de TC de tórax

Hallazgos:
Arbol tráqueo-bronquial principal permeable. No se observa imágenes de condensación. Opacidad nodular sólida de 14 mm en el segmento basal anterior del lóbulo inferior derecho (imagen 125), en relación a trayecto de material de sutura. Nódulos pulmonares de 6 mm en el segmento basal anterior del lóbulo inferior derecho (imagen 150) y en el segmento basal posterior del lóbulo inferior derecho (imagen 130), nódulo de 4 mm paracisural en el segmento anterior del lóbulo superior derecho (imagen 93). Superficies pleurales y pericárdica sin alteraciones. Cambios de aspecto secuelar postquirúrgico en el lóbulo superior izquierdo. Corazón de tamaño normal. Calcificaciones de las arterias coronarias. Grandes vasos mediastínicos de calibre y trayecto conservado. Ateromatosis aórtica y de vasos supraaórticos calcificada. No se observa linfonodos mediastínicos mayores de 10 mm de diámetro menor. Hernia hiatal por deslizamiento. Fractura del arco costal anterior de la 5° costilla izquierda, con signos de consolidación en evolución.. Pequeña hernia diafragmática posterior derecha con contenido adiposo.

Impresión:
Nódulos pulmonares derechos de naturaleza indeterminada. Ateromatosis aórtica y coronaria. Hernia hiatal. Fractura del 5° arco costal izquierdo.